Tomografía computada de tórax
Descripción de hallazgos: Examen técnicamente adecuado, con buena opacificación de la arteria pulmonar y sus ramas. No se observan defectos de llene en el árbol arterial pulmonar compatibles con trombos. Tronco de la arteria pulmonar de 29 mm de diámetro. Cámaras cardiacas de tamaño conservado, con relación VD/VI < 1. Aorta de calibre normal, con placas ateromatosas calcificadas en el cayado y en la aorta descendente. No se observan linfonodos mediastínicos aumentados de tamaño. Superficies pleurales y pericardio sin alteraciones. Árbol traqueo-bronquial principal permeable. No se observan focos de condensación. Bronquiectasias cilíndricas en ambas bases y en el lóbulo medio. Trazas de enfisema centrolobulillar y panacinar. Bandas atelectásicas bibasales. Esqueleto torácico sin lesiones traumáticas ni infiltrativas evidentes.
Impresión: Examen sin evidencias de tromboembolismo pulmonar. Bronquiectasias bilaterales, mayores en ambas bases y en el lóbulo medio. Trazas de enfisema centrolobulillar y panacinar. Ateromatosis aórtica.